TC DE TÓRAX
ANTECEDENTES: Sospecha de COVID. Se compara con tomografía computada del 02/03/2020.
DESCRIPCIÓN DE HALLAZGOS: Han aumentado las opacidades nodulares centrolobulillares bilaterales con morfología en árbol en brote y también han aparecido nuevas lesiones con cavitación central. Han aparecido algunos focos de vidrio esmerilado redondeados periféricos en el segmento posterior del lóbulo superior derecho y otro foco de vidrio esmerilado reticular con algunas bronquiolectasias por tracción en el lóbulo superior izquierdo adyacente a la cisura. Han disminuido los focos de relleno alveolar bilaterales y condensaciones hacia ambas bases pulmonares. También han disminuido de tamaño el foco de condensación excavado con nivel hidroaéreo, en el segmento basal posterior del lóbulo inferior izquierdo, actualmente mide 37 mm de diámetro mayor, permanece estable en la otra lesión cavitada en el mismo segmento que mide 20 mm, que no presenta nivel hidroaéreo. Se han resuelto los focos en vidrio esmerilado parcheados del lóbulo medio. Engrosamiento pleuroparenquimatoso apical bilateral y bandas parenquimatosas retractiles, posiblemente cicatriciales, sin cambios. Bulas bilaterales, mayores en lóbulo superior izquierdo de hasta 29 mm. Secreciones mucosas en tráquea y en bronquios fuente izquierdo y segmentarios del lóbulo inferior izquierdo, algunos de últimos ocupados completamente por contenido hipodenso. Corazón de tamaño normal. Superficies pleurales y pericardio sin alteraciones. Grandes vasos mediastínicos permeables de calibre conservado. Calcificaciones parietales en arteria subclavias y arco aórtico. Adenopatías hiliares bilaterales de hasta 12 mm. Esqueleto torácico sin lesiones agresivas evidentes.
IMPRESIÓN DIAGNÓSTICA: Mayor cuantía de nódulos centrolobulillares con cavitaciones e imágenes de relleno alveolar multifocales y condensaciones bibasales de aspecto infeccioso inflamatorio. Considerar infección por micobacteria o germen atípico. Examen atípico para Covid 19 Lesión cavitada con nivel hidroaéreo en lóbulo inferior izquierdo de menor tamaño. Ateromatosis aórtica y de vasos supraaórticos. Bulas y cambios cicatriciales en ambos ápices pulmonares. Adenopatías hiliares bilaterales.